Informe de TC de tórax
Descripción de hallazgos: Vía aérea principal permeable. Pulmones poco insuflados. Tenues imágenes de enfisema. Nódulo sólido de contornos lobulados y especulados, con pequeñas imágenes de broncograma aéreo en el segmento posterior del lóbulo superior derecho de 13 mm. Dos nódulos sólidos de 5 y 4 mm. en el segmento lateral del lóbulo medio y nódulo de 5 mm. en la língula. Pequeño nódulo en vidrio esmerilado de 3 mm. en el segmento anterior del lóbulo superior izquierdo. Pequeños focos periféricos de relleno alveolar en los lóbulos inferiores asociados a fenómenos atelectásicos. No se observa derrame pleural ni neumotórax. Grandes vasos mediastínicos de calibre conservado, con placas de ateromas calcificadas parietales aórticas. Corazón de tamaño conservado. Leve cantidad de líquido pericárdico. Linfonodos mediastínicos de tamaño normal. Aumento difuso de tamaño de la glándula tiroides. Nódulo hipodenso suprarrenal derecho de 21 mm. Alteración de la estructura ósea de la diáfisis humeral derecha con un patrón permeativo.
Impresión diagnóstica: Nódulo pulmonar derecho sospechoso de una lesión neoplásica. Nódulos pulmonares sólidos bilaterales y nódulo en vidrio esmerilado pulmonar izquierdo de naturaleza indeterminada. Pequeños focos de condensación y atelectasias periféricas en los lóbulos inferiores. Ateromatosis cálcica aórtica. Bocio difuso. Nódulo suprarrenal derecho hipodenso.